TOMOGRAFÍA COMPUTADA DE TÓRAX
DESCRIPCIÓN DE HALLAZGOS: Examen técnicamente adecuado, con buena opacificación del tronco de arteria pulmonar. Dilatación y defecto de lleno central en rama para el segmento apical del lóbulo superior derecho compatible con trombo. El tronco de la arteria pulmonar mide 26 mm de diámetro. Restantes vasos mediastínicos de calibre y trayecto conservados. Escasas calcificaciones parietales en porción sinusal de la aorta. Leve dilatación ventricular izquierda. Relación VD/VI menor de 1. Placas calcificadas en arterias coronarias. Árbol tráqueo-bronquial principal permeable. Opacidad nodular de bordes espiculados en el segmento ápico-posterior del lóbulo superior izquierdo, determina retracción pleuroparenquimatosa y dilatación de los bronquios adyacentes, mide aproximadamente 45 x 34 mm en sus mayores dimensiones en el plano axial. No se observa focos de condensación. Moderado enfisema pulmonar centrolobulillar. No se identifica adenopatías mediastínicas Esqueleto torácico sin lesiones infiltrativas evidentes. Secuela de fractura del cuarto arco costal anterior derecho.
IMPRESIÓN: Tromboembolismo pulmonar segmentario del lóbulo superior derecho, sin evidencias de sobrecarga ventricular derecha. Lesión focal pulmonar del lóbulo superior izquierdo sospechosa de una lesión neoplásica. Moderado enfisema pulmonar. Dilatación ventricular izquierda. Ateromatosis aortocoronaria.